Hallazgos: Tráquea y bronquios principales permeables Pulmones poco insuflados. Artefacto movimiento respiratorio, que limita parcialmente la evaluación. Focos de condensación y relleno alveolar en ambos lóbulos superiores mayor a derecha, que en su mayoría han disminuido levemente de densidad. También se observan otros focos relleno alveolar en ambos lóbulos inferiores, aumentado levemente los de la base pulmonar izquierda. El foco basal izquierdo en control actual muestra un área central con densidad en vidrio esmerilado, marginado por la condensación. Se ha agregado un pequeño foco de condensación nodular en el segmento basal posterior del lóbulo inferior derecho y han aumentado significativamente las numerosas opacidades micro nodulares centrolobulillares que son posibles observar en el lóbulo inferior derecho y medio. Se ha resuelto el derrame pleural derecho. Persiste el derrame pleural izquierdo de leve mayor cuantía. Aumento del derrame pericárdico, siendo actualmente leve a moderado, con grosor de 13 mm y densidad de 50 UH. Aumento de densidad del tejido adiposo en mediastino anterior y leve cantidad de burbujas aéreas. Grandes vasos mediastínicos de calibre y trayecto conservados. Vías venosas yugular derecha y yugulo- subclavia izquierda con extremo distal del catéter en aurícula derecha. Sonda enteral por esófago torácico con extremo distal a nivel gástrico. Resto sin cambios.
Impresión: Opacidades pulmonares multifocales, agregándose algunos nuevos focos en lóbulos inferiores y numerosas opacidades centrolobulillares, sugerentes de un proceso inflamatorio - Infeccioso. Foco de condensación basal izquierdo, que por sus características considerar realizar Angiotac de tórax próximo control, para descartar tromboembolismo. Aumento del leve derrame pleural izquierdo. Resolución del derrame pleural derecho. Leve aumento del derrame pericardio, siendo actualmente de leve a moderado ¿hemático?. Leve neumomediastino y cambios inflamatorios en mediastino anterior.